Hallazgos: Árbol traqueo-bronquial principal permeable. Ascenso del hemidiafragma izquierdo con atelectasia del lóbulo inferior izquierdo. El nódulo pulmonar anteriormente descrito se encuentra en el espesor de la atelectasia. Algunas atelectasias subsegmentarias basales derechas. No se observan nódulos pulmonares. Derrame pleural marginal izquierdo. Corazón de tamaño normal. Leve derrame pericárdico. Linfonodos mediastinicos menores de 10 mm de diámetro. La adenopatia subcarinal antes descrita de similar tamaño que en estudio anterior (13 mm). Grandes vasos mediastínicos de calibre y tamaño normal. Calcificación en las arterias coronarias. Leve engrosamiento de la pared esofágica. Esqueleto torácico sin lesiones traumáticas ni infiltrativas evidentes. Persisten las adenopatías cervicales inferiores izquierdas.
Impresión: Ascenso del hemidiafragma izquierdo. Atelectasia en el lóbulo inferior izquierdo. Derrame pleural marginal izquierdo. Leve derrame pericárdico. Adenopatía subcarinal sin cambios.